Tomografía computada de tórax
Descripción de hallazgos: Acentuado artefacto de movimiento respiratorio y estudio en espiración. Adecuado contraste de arteria pulmonar y ramas principales. No se observa defectos de llene sugerente de trombos. El tronco de la arteria pulmonar mide aproximadamente 27 mm. Corazón globalmente aumentado de tamaño, con una relación VD-VI menor a 1. Aneurisma sacular de la región septo-apical del ventrículo izquierdo de aproximadamente 31 mm, el que se contrasta en forma levemente más tardía que el resto de la cavidad y que presenta algunas calcificaciones en su pared. Moderada cantidad de líquido pericárdico. Extensas calcificaciones en arterias coronarias. Signos de cirugía de revascularización miocárdica. Electrodos epicárdicos. Aorta torácica permeable, de calibre conservado, con placas de ateroma parietales calcificadas. Linfonodos mediastínicos paratraqueales superiores e inferiores bilaterales levemente aumentados de tamaño. Traquea y bronquios fuentes permeables. Focos de relleno alveolar pulmonares bilaterales de distribución en parche, algunos peribroncovasculares y otros periféricos, mas evidentes que en estudio previo. Atelectasia de língula y lóbulo inferior izquierdos. Leve derrame pleural derecho, menor que en estudio previo, y extenso derrame pleural izquierdo, mayor que en estudio previo. No se observa neumotórax. Alambres de cerclaje esternales continuos. Fracturas costales derechas múltiples, y fractura de C1 izquierda.
Impresión diagnóstica: Examen sin evidencia de tromboembolismo pulmonar. Cardiomegalia con aneurisma sacular septo-apical del ventrículo izquierdo, sin variacion. Moderado derrame pericárdico. Extenso derrame pleural izquierdo y leve a derecha. Atelectasia de língula y lóbulo inferior izquierdo. Focos de relleno alveolar bilaterales multifocales, sugerentes de neumonia.